Informe de TC de tórax

Hallazgos:
En el territorio vascular pulmonar se observa defectos de llene en arterias para el segmento anterior del lóbulo superior derecho, arterias para el segmento anterior del lóbulo inferior derecho, lóbulo medio y arteria para el segmento lateral del lóbulo inferior izquierdo, compatibles con tromboembolismo. El tronco de la arteria pulmonar mide 2,9 cm. La relación ventrículo derecho - ventrículo izquierdo es mayor de 1. Corazón aumentado de tamaño, especialmente la aurícula izquierda. Ateromatosis aórtica. No se observa linfonodos mediastínicos aumentados de tamaño. Vena cava prominente. Moderado derrame pleural bilateral. En el parénquima pulmonar se observan focos de relleno alveolar en las regiones superiores, de distribución central, asociado a engrosamiento de septos interlobulillares y de paredes bronquiale, con aspecto de edema pulmonar. En los lóbulos inferiores se observa condensación asociada al derrame. Glándulas suprarrenales normales. Quistes hepáticos. Cicatrices renales izquierdas.

Impresión diagnóstica:
Tromboembolismo pulmonar. Cardiomegalia especialmente a expensas de la aurícula izquierda. Signos de edema pulmonar. Derrame pleural bilateral.